TOMOGRAFÍA COMPUTADA DE TÓRAX
DESCRIPCIÓN DE HALLAZGOS: Árbol tráqueo - bronquial principal permeable. No se observan imágenes de condensación. Nódulo periférico en el LID de 3 mm, sin cambios (imagen 81) Superficies pleurales y pericardio sin alteraciones. Corazón de tamaño normal. Grandes vasos mediastínicos sin variaciones. No se observan trombos en la circulación pulmonar. No se observan linfonodos mediastínicos mayores a 10 mm. Esqueleto torácico sin lesiones. Cambios degenerativos de columna. Esófago moderadamente distendido, con contenido hidroaéreo, sin factor obstructivo evidente.
IMPRESIÓN DIAGNÓSTICA: Nódulo pulmonar en el lóbulo inferior derecho sin cambios respecto a estudio previo.